TC de tórax
Descripción de hallazgos: Tráquea y bronquios principales permeables, de calibre normal. Atelectasias basales bilaterales subsegmentarias. No observo condensación, nódulos, derrame pleural ni neumotórax. No se observa linfonodos mediastínicos mayores de 10 mm. Corazón aumentada de tamaño. No observo derrame pericárdico. Aorta de calibre normal con placas de ateromatosis calcificada. Mide: - Anillo valvular: 25 mm. - Aorta ascendente proximal: 30 mm. - Itsmo: 28 mm - Aorta descendente: 26 mm. Tronco arteria pulmonar de 25 mm. Se identifica un aneurisma fusiforme de la arteria pulmonar derecha de 36 x 24 mm. Acuñamiento de cuerpo vertebral T12. Cambio degenerativo columna vertebral. Secuela de fractura en vértebras T10-11 a derecha. Hernia hiatal con ascenso del fondo y en parte del cuerpo gástrico.
Impresión diagnóstica: Aneurisma fusiforme de arteria pulmonar derecha. Cardiomegalia. Fractura de cuerpo vertebral T12. Secuela de fracturas vertebrales derechas. Hernia hiatal.